TC de tórax

Hallazgos:
Tráquea y bronquios principales permeables. Grandes vasos mediastínicos de trayecto y calibre normal. Tronco de la arteria pulmonar mide 27 mm. Placas ateromatosas calcificadas en la aorta y en las arterias coronarias. No son visibles imágenes de condensación. Nódulos pulmonares sólidos de 5 mm ubicado en el segmento superior del lóbulo inferior derecho (imagen 149), de 5 mm en el segmento apicoposterior del LSI (imagen 73) y de 3 mm en los segmentos apicoposterior de lóbulo superior izquierdo (imagen 29) y basal posterior del LII (imagen 161). Atelectasia subsegmentaria lingular. Escaso enfisema pulmonar centrolobulillar. Superficies pleurales sin alteraciones. No hay derrame pleural. En el mediastino prevascular se observa una imagen nodular de contornos lobulados parcialmente definidos, sólida, que mide aproximadamente 30 mm en su eje mayor en el plano axial, ubicada por delante de la aorta ascendente distal y del tronco arteria pulmonar, conservando un plano de clivaje adiposo con estas estructuras, no presenta calcificaciones ni áreas quísticas. Linfonodo paratraqueal inferior derecho de 13 mm. Linfonodos subcarinales, prevascular e hiliares derechos de hasta 10 mm. Corazón de tamaño normal. No hay derrame pericárdico. Stent en arteria DA. Esqueleto torácico sin lesiones infiltrativas ni traumáticas.

Impresión diagnóstica:
Pequeños nódulos pulmonares bilaterales de naturaleza indeterminada. Nódulo sólido mediastínico anterior, indeterminado, pudiera ser de origen tímico o corresponder a adenopatía. Pequeñas adenopatías mediastínicas. Mínimo enfisema pulmonar. Ateromatosis aortocoronaria.